Tomografía computada de tórax

Hallazgos:
Tráquea y bronquios principales permeables. Ha aumentado el derrame pleural, actualmente moderado bilateral, con atelectasias de los segmentos basales del lóbulo inferior izquierdo y de todo el lóbulo inferior derecho. Atelectasia parcial del segmento medial del lóbulo medio asociado a bronquiectasias cilíndricas, sin cambios. Opacidades de atenuación en vidrio esmerilado parcheadas peribroncovasculares en lóbulos superiores y lóbulo medio. Nódulos de 5 mm (imagen 132) y de 4 mm (imagen 152) en el segmento lateral del lóbulo medio, sin cambios significativos. Se ha instalado un catéter percutáneo izquierdo con extremo distal en receso costofrénico ipsilateral. Mínimo neumotórax izquierdo. Grandes vasos mediastínicos de calibre y trayecto normales, permeables. Corazón de tamaño normal. No se observa derrame pericárdico. Linfonodos paratraqueales inferiores derechos e hiliares bilaterales de hasta 10 mm. Dilatación esofágica con contenido líquido y medio de contraste en su lumen. Material de sutura en esófago inferior. Esqueleto torácico sin evidencia de lesiones traumáticas ni infiltrativas evidentes. Aumento de densidad del tejido adiposo subcutáneo de la pared toracoabdominal compatible con edema.

Impresión:
Derrame pleural bilateral moderado. Atelectasia lobar inferior derecha y parcial del lóbulo inferior izquierdo. Mínimo neumotórax izquierdo. Infiltrado en vidrio esmerilado parcheado en lóbulos superiores y medio, puede corresponder a patología inflamatoria. Nódulos pulmonares derechos, sin cambios. Adenopatías hiliares y mediastínicas.